TC de tórax
Descripción de hallazgos: Árbol traqueo bronquial principal permeable. Enfisema centrolobulillar de predominio apical bilateral y enfisema paraseptal de predominio en lóbulos medios, de similar cuantía que examen previo. Panalización de predominio en lóbulos inferiores mayor a derecha de distribución subpleural en el eje axial, con gradiente mayor hacia las bases, asociado a bronquiectasias y bronquioloectasias por tracción de mayor cuantía que en examen previo. Imágenes de relleno alveolar que comprometen el lóbulo inferior derecho, de distribución peribroncovascular y periférica, que estar en relación a las áreas de panal. Pleura y pericardio sin alteraciones. Placas ateromatosas calcificadas a nivel de la aorta, vasos supra aórticos. arterias coronarias y tronco celíaco. Dilatación de aorta ascendente con diámetro máximo de 45 mm. El tronco de la arteria pulmonar es de calibre normal, mide 24 mm. Adenopatía paratraqueal inferior derecha, mide 13 mm de diámetro menor sin cambios. No se identifican lesiones óseas traumáticas ni destructivas. Espondilosis dorsal. Esclerosis y calcificación del ligamento longitudinal anterior de T5 a T9. Diastasis de musculos rectos abdominales.
Impresión: Síndrome combinado de enfisema y fibrosis (UIP) de similar cuantía que en el examen previo. Se agregan imágenes de relleno alveolar y engrosamiento intersticial en la base derecha, que pueden estar en contexto inflamatorio, sin poder descartar un proceso neoplásico subyacente. Ateromatosis aorto coronaria y de vasos supra aórticos.